Descripción de hallazgos:
Tráquea y bronquios principales permeables. Enfisema pulmonar centrolobulillar confluente y moderado paraseptal de predominio en lóbulos superiores. Se asocia discreto retículo periférico pulmonar bilateral, mayor en bases. Múltiples nódulos pulmonares sólidos bilaterales, algunos de bordes irregulares, de distribución aleatoria y que comprometen los distintos lóbulos pulmonares, con uno de mayor tamaño de 17 mm ubicado en el lóbulo superior izquierdo (imagen 117), el cual muestra contornos levemente espiculados. No se identifican focos de condensación. No se observa derrame pleural ni pericárdico. Corazón de tamaño normal. Grandes vasos mediastínicos de calibre y trayecto normal. Aorta torácica y troncos vasculares supraaórticos permeables y de calibre conservado, con placas de ateroma parcialmente calcificadas en las paredes. Múltiples adenopatías con centro hipodenso de hasta 15 mm que comprometen distintos grupos mediastínicos incluyendo paratraqueales superiores e inferiores derechos, paraaórticos, hiliares bilaterales y subcarinal. También se identifican otras pequeñas adenopatías paracardíacas, periesofágicas, periaórticas, retrocrurales y en cadena mamaria interna izquierda de hasta 7 mm. En región supraclavicular derecha se observa una adenopatía de 13 mm, con centro hipodenso. No se identifican lesiones óseas destructivas evidentes en esqueleto torácico..

Impresión:
Múltiples nódulos pulmonares bilaterales de aspecto metastásico. Considerar dentro de las posibilidades neoplasia primaria de origen broncogénico. Múltiples adenopatías mediastínicas e hiliares bilaterales, retrocrurales, en cadena mamaria interna izquierda y supraclavicular derecha. Moderado enfisema pulmonar y opacidades reticulares, en contexto de enfermedad por habito tabáquico. Ateromatosis aórtica y de vasos supraaórticos.